Hallazgos: Árbol traqueo-bronquial principal permeable. Opacidades en vidrio esmerilado pseudonodulares, algunas de estas condensantes, de distribución periférica y peribroncovascular, que compromete todos los lóbulos pulmonares, con predominio los segmentos posteriores y más acentuados hacia las bases. Superficie pleural y pericardio sin alteraciones. Corazón de tamaño normal. Grandes vasos mediastínicos de trayecto y calibre normales. No se observan linfonodos mediastínicos mayores a 10 mm. Esqueleto torácico sin lesiones traumáticas ni de aspecto agresivo. Disminución de las densidad hepática en forma difusa.
Impresión diagnóstica: Hallazgos altamente sugerentes de neumonía por COVID-19. Esteatosis hepática.